Informe de TC de tórax
Descripción de hallazgos: Árbol tráqueo-bronquial principal permeable. Grandes vasos mediastínicos de trayecto y calibre normal. Pulmones bien insuflados, sin imágenes de condensación ni nódulos. No se observa derrame pleural. Algunos linfonodos paratraqueales de hasta 10 mm. Linfonodos axilares bilaterales de tamaño normal. Corazón de tamaño normal.
Impresión: Linfonodos paratraqueales levemente aumentados de tamaño.